Hallazgos: Disminución de derrame pleural derecho, con menor cantidad de imágenes espontáneamente hiperdensas compatibles con coágulos. Se identifican dos tubos de drenaje pleural cuyos extremos distales se encuentran en plano pleural subpulmonar y apical posterior derechos. Lóbulo inferior derecho se presenta mas expandido, con disminución de atelectasia pasiva persistiendo el foco de condensación. Leve disminución de tamaño de atelectasia y condensación del segmento posterior del lóbulo superior derecho. El componente locular cisural del derrame pleural se ha mantenido de similares características. Derrame pleural leve a izquierda, sin realce de las hojas pleurales, asociado a foco de condensación del segmento basal posterior del lobulo inferior izquierdo., sin cambios. Múltiples fracturas costales de los arcos costales anteriores a derecha, con fenómenos de osteolisis y reacción perióstica, y asociadas a engrosamiento de partes blandas en torno a focos de fractura, el cual se ha mantenido estable. Colección líquida parcialmente intramuscular de la región pectoral derecha ha disminuido de tamaño. Tubo endotraqueal a 5,4 cm de la carina. Aorta torácica de calibre normal. Arteria pulmonar dilatada hasta 4 cm, permeable. Corazón globalmente aumentado de tamaño. Pericardio fino, sin derrame. Linfonodos aumentados de tamaño prevascular y paratraqueales inferiores.